TC DE TÓRAX
ANTECEDENTES CLÍNICOS: Cáncer gástrico.
HALLAZGOS: Vía aérea principal permeable. No se observa condensaciones ni nódulos pulmonares mayores de 5 mm. Superficie pleural lisa, sin derrame. Grandes vasos mediastínicos permeables y de calibre conservado, con extensas placas de ateromas aórticas parietales de predominio hipodenso, de superficie irregular en el arco distal. Corazón de tamaño normal, no se observa derrame pericárdico. Linfonodos mediastínicos de tamaño normal. Esqueleto torácico sin lesiones traumáticas o infiltrativas.
IMPRESIÓN: Sin evidencia de diseminación secundaria. Ateromatosis aórtica, con placas de aspecto vulnerable en el arco. Nódulo tiroideo derecho.